Informe de TC de tórax
Hallazgos: Examen técnicamente adecuado, con buena opacificación de la arteria pulmonar y sus ramas. La arteria pulmonar derecha presenta un defecto de llene central compatible con un trombo agudo, que compromete todas sus ramas. A izquierda, se identifican otros defectos de llene de la arteria pulmonar, ubicados en la rama para el lóbulo superior, segmento superior del lóbulo inferior y ramas de los segmentos basales del mismo lóbulo. Tronco de la arteria pulmonar de 22 mm de diámetro. Cámaras cardiacas de tamaño conservado, con relación VD/VI < 1. Grandes vasos mediastínicos sin alteraciones. Árbol traqueo-bronquial principal permeable. Pulmones adecuadamente insuflados, sin imágenes de condensación ni nódulos sospechosos. Superficies pleurales y pericardio sin alteraciones. No se observan linfonodos mediastínicos aumentados de tamaño. Esqueleto torácico sin lesiones traumáticas ni infiltrativas evidentes.
Impresión diagnóstica: Tromboembolismo pulmonar multisegmentario bilateral, de aspecto agudo, sin signos de sobrecarga ventricular derecha. Nota: Se avisa sobre resultado del examen a Enfermera de turno. EU. [NOMBRE].